Tomografía computada de tórax
Hallazgos: Árbol tráqueo-bronquial principal permeable. No se observa imágenes de condensación. No se observa derrame pleural ni neumotórax. Grandes vasos mediastínicos de calibre y trayecto normal. Finas calcificaciones parietales en arco aórtico. Linfonodos mediastínicos de tamaño normal. Corazón de tamaño normal. No se observa derrame pericárdico.
Impresión diagnóstica: Examen sin hallazgos significativos.